INFORME DE TC DE TÓRAX
ANTECEDENTES CLÍNICOS: Sepsis de foco abdominal. Paro cardiorrespiratorio recuperado. Evaluación de otros focos. Se compara con TC de tórax de hace 10 días.
HALLAZGOS: Árbol traqueo-bronquial principal permeable. Cánula de traqueostomía bien situada, a aproximadamente 30 mm de la carina. Por sobre la traqueostomía, la tráquea está ocluida por secreciones hipodensas. Leve dilatación bronquial cilíndrica de lóbulos inferiores, tapones mucosos en bronquios segmentarios y subsegmentarios de los lóbulos inferiores y del lóbulo superior derecho, sin variaciones significativas. Atelectasias parcial del lóbulo inferior derecho y en banda en el lóbulo inferior izquierdo y língula, sin cambios significativos. No han aparecido focos de condensación. No se observa nódulos sospechosos. No se observa engrosamiento ni derrame pleural. Tampoco hay neumotórax. Corazón de tamaño normal. No se observa engrosamiento ni derrame pericárdico. Grandes vasos mediastínicos permeables y de calibre conservado. Catéter venoso subclavio izquierdo con extremo distal en aurícula derecha. No se identifica adenopatías hiliares ni mediastínicas. Esqueleto torácico sin lesiones infiltrativas. Secuelas de fracturas en arcos costales anteriores bilaterales.
IMPRESIÓN DIAGNÓSTICA: Atelectasias bibasales, con ocupación de bronquios segmentarios por secreciones. Resto del examen sin variaciones.